Tomografía computada de tórax
Hallazgos: Vía aérea principal permeable. Divertículo traqueal posterolateral derecho. No se observa focos de condensación ni nódulos pulmonares de carácter sospechoso. Bandas atelectásicas bibasales. Grandes vasos mediastínicos permeables. Placas de ateroma calcificadas y no calcificadas en aorta y troncos supraaórticos. Pequeña saliente de perfil de aspecto inferior del arco aórtico de 5 x 5 x 12 mm. Corazón aumentado de tamaño por dilatación de las aurículas. Leve cantidad líquido pericárdico. Calcificaciones en arterias coronarias. Derrame pleural laminar bilateral. Hernias diafragmáticas posteriores con contenido adiposo, sin signos de complicación. No se observaron adenopatías. Sin lesiones óseas de carácter agresivo.
Impresión: Ateromatosis aortocoronaria y de troncos supraaórticos. Pequeño aneurisma sacular del arco aórtico. Dilatación biauricular.